TC de tórax

Descripción de hallazgos:
Árbol traqueo-bronquial principal permeable. Engrosamiento difuso de las paredes bronquiales. No se observa imágenes de condensación ni nódulos sospechosos. Moderado enfisema pulmonar, de predominio paraseptal sustancial, con bulas de hasta 58 mm en ambos ápices pulmonares. Densidades micronodulares centrolobulillares en vidrio esmerilado poco definidas periféricas en los lóbulos superiores. Tenue vidrio esmerilado de predominio periférico los lóbulos inferiores, algo mayor a derecha. Superficies pleurales y pericardio sin alteraciones. Corazón de tamaño normal. Grandes vasos mediastínicos de trayecto y calibre normales. No se observa linfonodos mediastínicos mayores a 10 mm. Esqueleto torácico sin lesiones infiltrativas ni destructivas. Clips quirúrgicos en lecho vesicular. Nódulos hipodensos renales bilaterales de aspecto quístico.

Impresión diagnóstica:
Enfisema pulmonar moderado, bronquiolitis respiratoria y enfermedad pulmonar difusa leve no fibrosante (neumonía descamativa), en relación con hábito tabáquico.